Hallazgos: Vía aérea central permeable. En este control se han resuelto las opacidades con atenuación en vidrio esmerilado y los nódulos centrolobulillares bilaterales al igual que el engrosamiento septal. Han aparecido dos focos de condensación con un área central con atenuación en vidrio esmerilado, ubicados en la periferia de segmentos basales laterales en lóbulos interiores, en contacto con la superficie pleural y con algunas bandas atelectásicas adyacentes. Disminución de tamaño del foco condensación en contacto con la cisura mayor del segmento basal anterior del lóbulo inferior derecho. No se identifica nódulos sospechosos. No se reconoce derrame pleural. Corazón de tamaño normal. Ateromatosis calcificada de vasos coronarios. No se identifica derrame pericárdico. No se identifica adenopatías mediastínicas. Esqueleto sin lesiones infiltrativas.
Impresión: Resolución del vidrio esmerilado y los nódulos centrolobulillares bilaterales. Focos de condensación bibasales periféricos, inespecíficos, por su morfología pudieran ser la evolución de un infarto - hemorragia pulmonar. Ateromatosis calcificada de vasos coronarios.